TC de tórax

Descripción de hallazgos:
Árbol traqueo-bronquial principal permeable. Pulmones bien insuflados, sin imágenes de condensación. Persiste nódulo de 3 mm en segmento medial del lóbulo medio, sin cambios (imagen 77). No se observan nuevos nódulos. Superficies pleurales y pericardio sin alteraciones. Corazón de tamaño normal. Grandes vasos mediastínicos de trayecto y calibre normales. No se observan linfonodos mediastínicos aumentados de tamaño. Esqueleto torácico sin lesiones infiltrativas evidentes. Reservorio subcutáneo pectoral derecho con catéter con extremo distal en aurícula derecha. Secuela traumática de segundo arco costal derecho.

Impresión diagnóstica:
Nódulo pulmonar en lóbulo medio, sin cambios.